Descripción de hallazgos:
Artefacto de movimiento que limita parcialmente el estudio. Vía aérea principal permeable. Tubo traqueal con extremo distal a 35 mm de la carina. Significativa reexpansión de las atelectasias de lóbulos inferiores. No han aparecido focos de condensación ni derrame pleural. Corazón de tamaño normal. Pericardio fino. Calcificaciones coronarias. Grandes vasos mediastínicos de trayecto y calibro normal. Ateromatosis aórtica. Catéteres venosos epicutáneo y yugular derechos ambos con extremo distal en unión cavoatrial. No se observa adenopatías mediastínicas. Adenopatía epipericárdica derecha de 12 mm sin cambios. Sonda enteral con extremo distal en cuerpo gástrico.

Impresión diagnóstica:
Significativa reexpansión de las atelectasias de lóbulos inferiores. Resto sin cambios significativos que consignar.